Informe de TC de tórax

Hallazgos:
Tráquea y bronquios principales permeables. Pequeñas bronquiectasias quísticas aisladas en el segmento apicoposterior del LSI y superior del LII. Tenues opacidades reticulares periféricas bilaterales, de predominio basal. No se observa panalización. No se observa focos de condensación ni derrame pleural. A derecha se identifican tres nódulos, todos menores de 2 mm, en los segmentos posterior del LS (img 51, img 54) y basal lateral del LI (img 102). A izquierda, algunos pequeños nódulos menores de 4 mm y un nódulo calcificado de aspecto benigno en el segmento lingular superior (img 71). Pericardio sin alteraciones. Corazón de tamaño normal. Calcificaciones coronarias. Grandes vasos mediastínicos de trayecto y calibre normal. Calcificaciones parietales aórticas. Linfonodos calcificados a nivel subaórtico, subcarinal e hiliar izquierdo. Secuelas de fractura antigua en 1er, 4º y 5º arcos costales anterioes izquierdos. Pequeño foco de enostosis en el 3er arco costal posterior derecho. Nódulo cutáneo de 9 mm en región pectoral izquierda, con densidad de líquido, puede corresponder a quiste de inclusión.

Impresión:
Signos de enfermedad pulmonar difusa con fibrosis leve, con patrón de posible UIP. Pequeños nódulos pulmonares, de carácter indeterminado. Calcificaciones aorto-coronarias.